TC de tórax
Hallazgos: Árbol tráqueo-bronquial principal permeable. Focos de condensación con broncograma aéreo en los lóbulos inferiores y segmento posterior del lóbulo superior derecho, asociado a disminución de volumen pulmonar. Focos de opacidad en vidrio esmerilado en lóbulos superiores de distribución peribronquial y periférica. Derrame pleural de moderada cuantía mayor a derecha con leve engrosamiento pleural de contorno liso a derecha. Grandes vasos mediastínicos de trayecto y calibre normal. Calcificaciones parietales aórticas. Corazón de tamaño normal. Calcificaciones de las arterias coronarias. No se observa linfonodos mediastínicos aumentados de tamaño. Vía venosa yugular derecha con extremo distal en confluencia de los troncos innominados. Tiroides aumentada de tamaño y de estructura heterogénea.
Impresión: Derrame pleural bilateral de moderada cuantía, mayor a derecha. Condensación y atelectasia en lóbulos inferiores y segmento posterior del lóbulo superior derecho. Focos de vidrio esmerilado bilateral que pueden estar en contexto de compromiso infeccioso. Calcificaciones parietales aórticas y coronarias.